TC de tórax

Descripción de hallazgos:
Árbol traqueo-bronquial principal permeable. Retículo subpleural y vidrio esmerilado de predominio en lóbulos inferiores asociado a bronquiectasias y bonquielectasias cilíndricas por tracción, de similar extensión. No se observa panalización. Algunos focos de mayor densidad en LID sin variaciones significativas. Persiste foco de densidad en vidrio esmerilado y pequeñas áreas condensantes, de menor densidad y algo más redondeado, en el segmento superior del LID que determina distorsión arquitectural con leve retracción de la cisura mayor y bronquielectasias. Nódulo pulmonar sólido de 7 mm ubicado en segmento basal anteromedial del LII (imagen 200) sin cambios. Persistes sin variaciones las imágenes nodulares con centro radiolúcido subpleurales de hasta 7 mm en el segmento basal lateral del LII (imágenes 211, 223 y 248). Trazas de enfisema centroacinar. Superficies pleurales y pericardio sin alteraciones. Corazón de tamaño normal. Calcificaciones coronarias y en plano valvular aórtico y mitral. Aorta ascendente dilatada hasta 40 mm, sin cambios. Placas cálcicas parietales aórticas y en troncos supraaórticos. Tronco de la arteria pulmonar mide 29 mm. No se observan linfonodos mediastínicos aumentados de tamaño. Linfonodos axilares prominentes sin cambios. Esqueleto torácico sin lesiones de aspecto agresivo.

Impresión:
Estabilidad de la enfermedad intersticial difusa fibrosante. Nódulos pulmonares izquierdos sin variaciones. Leve enfisema pulmonar. Dilatación de la aorta ascendente sin cambios. Ateromatosis aortocoronaria y supraaórtica. Degeneración cálcica valvular aórtica y mitral.